TC de tórax

Hallazgos:
La adenopatía hiliar derecha que media 2,4 cm ha reducido su diámetro a 1,1 cm. La adenopatía hiliar izquierda que medía 2.6 cm. ha reducido su diámetro a 1,6 cm La adenopatía paraórtica inferior de 1 cm. de diámetro no es visible. Nódulo del lóbulo inferior derecho de 6,5 mm , sin variaciones Persisten las imágenes de linfangitis carcinomatosa en el lóbulo inferior derecho, sin variaciones. Ha desaparecido el derrame pleural a izquierda de leve cuantía. Pequeño foco de relleno alveolar en el segmento basal posterior del lóbulo inferior izquierdo sin cambios . Los nodulos de partes blandas preestrénales han disminuido de tamaño, median 1,5 cm y actualmente no sobrepasan los 5 a 6 mm de diámetro. El engrosamiento irregular y densificacion del mediastino anterior ha disminuido (no se identifican lesiones medibles). Disminución de tamaño de las adenopatias axilares izquierdas ( una de 2,2 cm a 0,8 cm, otra de 2,7 a 0,9 cm, otra de 2,9 a 1,6 cm).